Descripción de hallazgos: En el lóbulo superior izquierdo se identifica un nódulo con atenuación en vidrio esmerilado de aproximadamente 4 mm de diámetro. El árbol tráqueo-bronquial principal se observa permeable. Cámaras cardíacas se observan de tamaño normal. No se observa derrame pleural. No se observa linfonodos mediastínicos aumentados de tamaño.
Impresión diagnóstica: Pequeño nódulo de naturaleza indeterminada en el lóbulo superior izquierdo.